INFORME DE TC DE TÓRAX

HALLAZGOS:
Árbol traqueo-bronquial principal permeable. Pulmones adecuadamente insuflados, sin condensaciones. Pequeñas bandas parenquimatosas apicales de aspecto cicatricial. Nódulos sólidos de hasta 4 mm en el LSI (imágenes 49, 72). Nódulos calcificados de aspecto benigno de 4 mm en el segmento anterior LSI (imagen 103), de 3 mm en la língula (imagen 210) y de 5 mm LII (imagen 220). Este último se corresponde con el nódulo visible en la radiografía. Enfisema centrolobulillar y paraseptal bilateral. Superficies pleurales y pericardio sin alteraciones. Corazón de tamaño normal. Leve dilatación de la región sinusal de la aorta. Mide 40 mm. Arteria pulmonar de calibre conservado. No se observan linfonodos mediastínicos aumentados de tamaño. Esqueleto torácico sin lesiones traumáticas ni infiltrativas evidentes. Leve acuñamiento de cuerpo vertebral dorsal medio. Incidentalmente se observan pequeños nódulos calcificados esplénicos.

IMPRESIÓN DIAGNÓSTICA:
Nódulos calcificados izquierdos. Uno de ellos corresponde al nódulo visible en la radiografía. Pequeños nódulos apicales inespecíficos. Enfisema pulmonar.